Hallazgos: Vía aérea principal permeable. En el segmento apical del lóbulo superior derecho se identifica un nódulo de 2 mm (imagen 25). No se identifica condensaciones. Superficies pleurales lisas. Corazón de tamaño normal. Pericardio sin alteraciones. Grandes vasos mediastínicos de calibre conservado. El tronco de la arteria pulmonar mide 23 mm. No se identifica linfonodos mediastínicos aumentados de tamaño. No se identifica lesiones óseas destructivas.
Impresión diagnóstica: Pequeño nódulo pulmonar derecho, inespecífico.